Informe de TC de tórax

Descripción de hallazgos:
Vía aérea principal permeable. Focos de vidrio esmerilado bilaterales parcheados asociados a engrosamiento septal, dando un patrón en "empedrado", que comprometen todos los lóbulos pulmonares, con cierto predominio a derecha, peribroncovasculares y periféricos, se acompañan en la periferia de focos de condensación, que son mayores en los lóbulos inferiores y de leve disminución de volumen. El parénquima pulmonar comprometido impresiona ser menos del 75%. No se observa neumotórax ni derrame pleural. Grandes vasos mediastínicos de calibre normal. Corazón de tamaño normal, se observa derrame pericárdico. Pequeña hernia hiatal por deslizamiento. No se observa adenopatías ni lesiones óseas de carácter agresivo. Calcificación de 7 mm en los planos cutáneo y subcutáneo de la pared torácica preesternal superior, inespecífica. Lesión focal hipodensa hepática en el segmento IV a de 18 mm, posiblemente quiste.

Impresión:
Neumonía multifocal, con patrón altamente sugerente de Covid 19. Pequeña hernia hiatal.